Hallazgos: Árbol tráqueo-bronquial principal permeable. Grandes vasos mediastínicos de trayecto y calibre normal. En el segmento apicoposterior del LSI se observa una opacidad focal en vidrio esmerilado de 6 mm (imagen 69), y otra en vidrio esmerilado de 4 mm (imagen 54). Pequeño nódulo sólido menor a 3 mm (imagen 79) en el LSI y otro de 2-3 mm en el segmento basal lateral del LII (imagen 169). Pequeño nódulo calcificado derecho. No se observa derrame pleural ni pericárdico No se identifican adenopatías mediastínicas Corazón de tamaño normal. No se observan lesiones óseas torácicas traumáticas ni destructivas
Impresión: Opacidades nodulares en vidrio esmerilado en el LSI. Se sugiere controlar.